Informe de TC de tórax
Hallazgos: Vía aérea principal permeable. Bronquiectasias cilíndricas en língula y lóbulo inferior izquierdo, asociado a engrosamiento bronquial e impactaciones mucosas. Foco de condensación en lóbulo inferior izquierdo. También se observan focos peribronquiales y opacidades centrolobulillares en vidrio esmerilado en el segmento anterior del lóbulo superior derecho, lóbulo medio y otras en segmentos basales anterior y medial del lóbulo inferior derecho. Atelectasias subsegmentarias bibasales. Derrame pleural laminar derecho y leve a izquierda. Grandes vasos mediastínicos de calibre y trayecto conservados. Ateromatosis calcificada aórtica y escasas en subclavia derecha. Corazón aumentado de tamaño. Calcificaciones en el plano anular mitral y válvular aórtico. No se reconoce derrame pericárdico. En situación pretraqueal, en tercio inferior de la tráquea, se identifica una lesión ovalada hipodensa de 37 mm de diámetro, de pared bien definida y con finas calcificaciones parietales. Esqueleto sin lesiones traumáticas ni infiltrativas. Quistes renales izquierdos de hasta 65 mm.
Impresión diagnóstica: Foco de condensación del lóbulo inferior izquierdo y opacidades centrolobulillares multifocales en vidrio esmerilado de aspecto inflamatorio infeccioso. Bronquiectasias cilíndricas en língula y lóbulo inferior izquierdo, asociado a engrosamiento bronquial e impactaciones mucosas, Derrame pleural leve izquierdo y laminar derecho. Lesión mediastínica pretraqueal, con calcificaciones periféricas, que no es posible caracterizar en este estudio. Cardiomegalia. Ateromatosis calcificada aórtica.